HALLAZGOS: Árbol traqueo-bronquial principal permeable. Pulmones adecuadamente insuflados, sin imágenes de condensación. Superficies pleurales y pericardio sin alteraciones. No se observa derrame pleural ni neumotorax. Corazón de tamaño normal. Grandes vasos mediastínicos de trayecto y calibre normales. El tronco de la arteria pulmonar mide 27mm No se observan linfonodos mediastínicos aumentados de tamaño. Esqueleto torácico sin lesiones. Tracto hiperdenso irregular con extensión al plano celular subcutáneo de la región escapular izquierda, compatible con el antecedente de trauma reciente.
IMPRESIÓN DIAGNÓSTICA: Lesión de partes blandas en región escapular izquierda.